INFORME DE TC DE TÓRAX
HALLAZGOS: Cambios post quirúrgicos de esternotomía, con alambres de cerclaje sin signos de fractura y una pequeña colección con densidad de partes blandas. Árbol traqueo-bronquial principal permeable. Pulmones adecuadamente insuflados, sin imágenes de condensación ni nódulos. Superficies pleurales y pericardio sin alteraciones. Leve cardiomegalia, a expensas de cavidades derechas. Grandes vasos mediastínicos de trayecto y calibre normales. No se observan linfonodos mediastínicos aumentados de tamaño. Esqueleto torácico sin lesiones de aspecto agresivo.
IMPRESIÓN DIAGNÓSTICA: Pequeño hematoma subcutáneo en relación a estereotomía. Aumento de tamaño de cavidades cardiacas de predominio derecho..